Hallazgos: Árbol traqueo-bronquial principal permeable. Persiste pequeña impactación mucosa distal en bronquio subsegmentario lateral del lóbulo medio. No se observa imágenes de condensación ni nódulos de aspecto sospechoso. No se observa derrame pleural. Corazón de tamaño normal. No se observa derrame pericárdico. Grandes vasos mediastínicos de trayecto y calibre conservados. No se observa linfonodos mediastínicos mayores de 10 mm. Esqueleto torácico sin lesiones traumáticas ni infiltrativas. Incurvación escoliótica de columna tóraco-lumbar de convexidad derecha.
Impresión: Control de cáncer de colon operado. Examen sin evidencias de diseminación torácica secundaria.